Descripción de hallazgos:
En la primera costilla derecha se observa una lesión lítica expansiva que compromete el cuerpo de la primera costilla en todo su trayecto, de estructura heterogénea, con intensa vascularización demostrada con el uso de contraste endovenoso. Adyacente a esta lesión se observa edema de las partes blandas tanto de los planos musculares como adiposos. En el vértice de la escápula derecha se observa una lesión lítica de similares características. En la región lateral de la segunda costilla derecha se observa una pequeña lesión lítica en el borde inferior con compromiso de la cortical y que mide 10 mm. de diámetro aproximadamente. En la región pectoral anterior se observan numerosos estructuras vasculares en un plano anterior a la lesión lítica de la primera costilla. La arteria subclavia derecha se observa permeable y de calibre normal. La vena subclavia derecha se visualiza disminuida de calibre y rodeada por el compromiso de partes blandas descrito, aunque no observo signos evidentes de invasión. Linfonodos cervicales de tamaño normal. Linfonodo mediastínico superior levemente aumentado de tamaño de 7 mm. de diámetro menor. Traquea y bronquios principales permeables. Múltiples pequeños nódulos pulmonares bilaterales de hasta 5 mm. de diámetro distribuidos al azar. Superficies pleurales normales. Grandes vasos de calibre y configuración normal. Placas de ateroma calcificadas en aorta y arterias coronarias.

Impresión diagnóstica:
Lesiones destructivas de aspecto neoplásico de la primera costilla y escápula derecha que pueden corresponder a metástasis. Múltiples nódulos pulmonares sospechosos de implantes secundarios. Indispensable correlación histológica.